TC de tórax

Hallazgos:
Examen técnicamente adecuado, con buena opacificación de la arteria pulmonar y sus ramas. No se observan defectos de llene en el árbol arterial pulmonar compatibles con trombos. Tronco de la arteria pulmonar de 29 mm de diámetro. Cámaras cardiacas de tamaño conservado, con relación VD/VI < 1. Electrodo marcapaso en VD. Grandes vasos mediastínicos sin alteraciones. Ateromatosis parietal calcica aortica y en el origen de los grandes vasos. Tubo traqueal con su extremo distal a 35 mm de la carina. Sonda enteral cursando a traves del esófago hacia el abdomen. No se observan linfonodos mediastínicos aumentados de tamaño. Pericardio sin alteraciones. Árbol traqueo-bronquial principal permeable. Evaluación del parenquima pulmonar limitada por artefacto de movimiento, en estas condiciones se observa engrosamiento del intersticio peribroncovascular y septal, asociado a tenue imagen en vidrio esmerilado bilateral y simétrico de predominio central y a leve derrame pleural bilateral, hallazgos compatibles con edema cardiogénico. Atelectasia pasiva de ambos lóbulos inferiores. Se aprecia fractura del segundo al quinto arco costal a derecha y del segundo, cuarto y quinto arcos costales izquierdos. Vía venosa en VCS.

Impresión:
Examen sin evidencias de tromboembolismo pulmonar. Signos de edema pulmonar cardiogenico. Fracturas de arcos costales bilaterales, según lo descrito.